Informe de TC de tórax
Hallazgos: Examen técnicamente limitado por artefactos de movimiento respiratorio. Árbol tráqueo-bronquial principal permeable. Calificación de anillos traqueales. Pulmones hipoinsuflados. Disminución de volumen y bronquiectasias en el segmento apical y posterior del LSD, de aspecto cicatricial Enfisema pulmonar centrolobulillar y paraseptal, de predominio en lóbulos superiores, con una bula de 27 mm en el lóbulo medio. En ambos campos pulmonares se observan áreas de retículo y panalización de distribución basal y periférica con bronquiolectasias por tracción. Vidrio esmerilado de distribución focal en lóbulos superiores y central en los lóbulos inferiores de mayor tamaño a derecha. Engrosamiento del intersticio peribroncovascular y áreas de engrosamiento septal. Leve derrame pleural bilateral, mayor a izquierda con densidad líquida. Placa pleural derecha no calcificada. Grandes vasos mediastínicos de trayecto y calibre normal. Tronco de arteria pulmonar mide 31 mm. Aorta ascendente 38 mm y Aorta descendente 30 mm. Ateromatosis aórtica y coronaria. Adenopatías mediastínicas paratraqueales derechas y subaórticas de hasta 13 mm. Corazón de tamaño normal.
Impresión: Enfisema pulmonar asociado a enfermedad pulmonar intersticial fibrosa. Leve aumento de calibre del tronco de la arteria pulmonar que puede estar en contexto de hipertensión pulmonar. Las opacidades en vidrio esmerilado posiblemente son de origen inflamatorio. Leve signos de congestión vascular y derrame pleural bilateral leve. Ateromatosis aórtica.